Informe de TC de tórax
Hallazgos: Árbol traqueo-bronquial principal permeable. No se observan focos de condensación. Pequeño nódulo solido de 4mm en el segmento apicoposterior del lóbulo superior izquierdo (imagen 100) sin cambios significativos. No han aparecido nuevos nódulos sospechosos. Banda atelectásica en el lóbulo inferior izquierdo. No se identifican engrosamientos pleurales ni derrame. Corazón de tamaño normal. Pericardio sin alteraciones. Grandes vasos mediastínicos de trayecto y calibre conservados. Linfonodos mediastínicos de tamaño normal. No se observan lesiones óseas destructivas en esqueleto torácico. Pequeños nódulos tiroideos derechos, menores de 5 mm.
Impresión: Nódulo en lóbulo superior izquierdo ya conocido, sin cambios en controles sucesivos. Pequeños nódulos tiroideos derechos.